TC de tórax
Descripción de hallazgos: Árbol traqueo-bronquial principal permeable. Pulmones adecuadamente insuflados, sin imágenes de condensación ni nódulos. Pequeño foco de vidrio esmerilado en el segmento anterior del lóbulo superior derecho. Leve enfisema paraseptal bilateral de predominio en ambos lóbulos superiores. Escasas opacidades lineales en los segmentos basales posteriores de ambos lóbulos inferiores, sugerente de hipoventilación. Superficies pleurales y pericardio sin alteraciones. Corazón de tamaño normal. Grandes vasos mediastínicos de trayecto y calibre normales. Ateromatosis aórtica y de vasos supraaórticos. Una un defecto de densidad global del borde signos de una mama densa en ojo colon no No se observan linfonodos mediastínicos aumentados de tamaño. Múltiples lesiones osteoblásticas en los cuerpos vertebrales dorsales, de aspecto secundario.
Impresión diagnóstica: Pequeño foco de vidrio esmerilado en el del lóbulo superior derecho, de aspecto inflamatorio-infeccioso. Leve enfisema paraseptal bilateral. Ateromatosis aórtica de vasos supraaórticos. Lesiones osteoblásticas multisegmentarias en los cuerpos vertebrales dorsales.